TC DE TÓRAX

HALLAZGOS:
Examen técnicamente adecuado, con buena opacificación de la arteria pulmonar y sus ramas. No se observan defectos de llene en el árbol arterial pulmonar compatibles con trombos. Tronco de la arteria pulmonar de 22 mm de diámetro. Cámaras cardiacas de tamaño conservado, con relación VD/VI < 1. Grandes vasos mediastínicos sin alteraciones. Ateromatosis cálcica coronaria y de troncos supraaórticos. No se observan linfonodos mediastínicos aumentados de tamaño. No se aprecia derrame pleural. Pericardio sin alteraciones. Árbol traqueo-bronquial principal permeable. Atelectasias bibasales subsegmentarias. No se identifica imágenes de condensación ni nódulos sospechosos. Resto del examen sin cambios respecto a estudio previo.

IMPRESIÓN:
Examen sin evidencias de tromboembolismo pulmonar.